TC de tórax

Hallazgos:
Árbol tráqueo-bronquial principal permeable. Nacimiento de arteria carótida izquierda desde tronco braquiocefálico derecho. Pequeños nódulos de 4 mm o menos, no sospechosos, algunos de los cuales corresponden a granulomas Bandas atelectásicas bibasales. Grandes vasos mediastínicos de trayecto y calibre normal. Como variante anatómica se observa No se observa derrame pleural. No se observa linfonodos mediastínicos aumentados de tamaño. Corazón de tamaño normal, sin derrame pericárdico. Glándulas suprarrenales normales.

Impresión:
Sin hallazgos sugerentes de vasculitis en el parénquima pulmonar.